Hallazgos:
Vía aérea central permeable. Pulmones insuflados con opacidades hipo ventilatorias basales bilaterales. Nódulo en vidrio esmerilado puro de 7 mm en lóbulo superior derecho (imagen 121). Imagen quística en lóbulo inferior derecho sin cambios. (Imagen 235). Imagen quística del lóbulo inferior izquierdo, y banda parenquimatosa adyacente, sin cambios (imagen 267). Bullas subpleurales en lóbulo superior izquierdo. No observo nuevos nódulos pulmonares. Corazón y grandes vasos de calibre y trayecto normal, no observo adenopatías mediastínicas. Las superficies pleurales, pericardio, presenta características normales.

Impresión:
Lesiones quísticas en lóbulos inferiores, y nódulo subsólido del lóbulo superior derecho, que no presentan variaciones significativas al comparar con estudio previo. Resto sin cambios.